TC DE TÓRAX

HALLAZGOS:
Árbol tráqueo bronquial principal permeable. No se observa focos de condensación. Opacidad nodular alargada en vidrio esmerilado del segmento inferior de la língula, que no presenta cambios significativos respecto al examen previo. En el segmento anterior del lóbulo superior izquierdo ha aparecido un nódulo sólido de 4 mm (imagen 53). Banda parenquimatosa en el LSD, de aspecto residual. Corazón de tamaño normal. Grandes vasos mediastínicos de trayecto y calibre normales. Ateromatosis de la aorta y de troncos supraaórticos. Linfonodos mediastínicos de tamaño conservado, algunos de ellos calcificados. No se observa derrame pleural. Esqueleto torácico con imagen esclerótica, sin variaciones significativas. Calcificaciones de la mama derecha, sin variaciones.

IMPRESIÓN:
Nódulo del lóbulo superior izquierdo de reciente aparición. Opacidad nodular lingular estable. Resto del estudio sin cambios significativos.